Hallazgos: Árbol tráqueo-bronquial principal permeable. Pequeño divertículo traqueal en la pared posterolateral derecha. No se observa imágenes de condensación. Pequeños nódulos pulmonares bilaterales de hasta 6 mm de distribución aleatoria. Nódulos calcificados de hasta 6 mm en el lóbulo superior izquierdo y bandas parenquimatosas retractiles apicales izquierdas, de aspecto cicatricial. Discreto engrosamiento septal bilateral liso y del intersticio axial. Leve derrame pleural bilateral y leve derrame pericárdico. Corazón de tamaño normal. Calcificación valvular aórtica y extensa ateromatosis calcificada de vasos coronarios. Grandes vasos mediastínicos de calibre conservado. Calcificaciones parietales aórticas y de troncos supraaórticos. No se observa linfonodos mediastínicos aumentados de tamaño. Esqueleto torácico sin lesiones traumáticas ni infiltrativas evidentes. Pequeña hernia hiatal por deslizamiento. En los segmentos visibles del abdomen no se identifican variaciones significativas con tomografía de 08/05/2018.
Impresión: Nódulos pulmonares bilaterales, de naturaleza indeterminada. Algunos signos de congestión pulmonar. Leve derrame pericárdico y pleural bilateral. Ateromatosis aórtica y de vasos coronarios.